Informe de TC de tórax
Antecedentes clínicos: Seguimiento de seminoma etapa 1.
Hallazgos: Tráquea y bronquios permeables, de calibre normal. Los pequeños nódulos pulmonares descritos previamente no presentan cambios, uno se ubica en el lóbulo superior derecho (imagen 50) otro en lóbulo medio (imagen 100) y otro el lóbulo superior izquierdo (imagen 30). No se observa aparición de otros nódulos. Superficies pleurales normales, sin derrame. Corazón y grandes vasos sin cambios. No se observan adenopatías hiliares o mediastínicas. No se identifican lesiones óseas.
Impresión diagnóstica: Pequeños nódulos pulmonares sin cambios al comparar con estudio previo.